Tomografía computada de tórax
Hallazgos: Árbol traqueo-bronquial principal permeable. No se observa imágenes de condensación. Nódulo de 3 mm en la língula (imagen 194). Nódulo de 3 mm en segmento basal posterior del lóbulo inferior derecho (imagen 213). Nódulos calcificados bilaterales el mayor de 6 mm en el LM, benignos. Superficies pleurales y pericardio sin alteraciones. Corazón de tamaño normal. Calcificaciones en anillo valvular aórtico. Grandes vasos mediastínicos de trayecto y calibre normales. Placas calcificadas aorticas. No se observan linfonodos mediastínicos aumentados de tamaño. Esqueleto torácico sin lesiones infiltrativas evidentes.
Impresión: Pequeños nódulos pulmonares bilaterales, inespecíficos. Ateromatosis aortica.